INFORME DE TC DE TÓRAX
HALLAZGOS: Examen técnicamente adecuado, con buena opacificación de la arteria pulmonar y sus ramas. No se observa defectos de llene en el árbol arterial pulmonar compatibles con trombos. Tronco de la arteria pulmonar aumentado de calibre, mide 32 mm. Aorta elongada, de calibre normal. Ateromatosis cálcica de la aorta y de vasos supraaórticos. Cámaras cardíacas de tamaño conservado, con relación VD/VI menor a 1. No se observa derrame pericárdico. Calcificación de arterias coronarias. Árbol traqueo-bronquial principal permeable. Ocupación bronquial casi completa por contenido hipodenso del bronquio intermedio y secreciones en ramas segmentarias del lóbulo inferior izquierdo. Atelectasia de gran parte del lóbulo medio y del lóbulo inferior derecho. Atelectasia parcial del lóbulo inferior izquierdo y atelectasias subsegmentarias en la língula. Regresión casi completa del foco de relleno alveolar en el segmento apical de lóbulo superior derecho. Algunas opacidades en vidrio esmerilado peribroncovasculares en el lóbulo superior izquierdo y en el segmento posterior del lóbulo superior derecho. Leve enfisema centrolobulillar en los lóbulos superiores. No se observa derrame pleural. Linfonodos cervicales inferiores derechos, mediastínicos paratraqueales inferiores derechos e hiliares derechos aumentados de tamaño hasta 14 mm, algunos parcialmente calcificados. Esqueleto torácico sin lesiones traumáticas ni infiltrativas.
IMPRESIÓN DIAGNÓSTICA: Sin evidencias de tromboembolismo pulmonar. Regresión significativa del foco de relleno alveolar del lóbulo superior derecho. Opacidades en vidrio esmerilado bilaterales de aspecto inflamatorio. Atelectasia de lóbulo medio y lóbulo inferior derecho, con signos de obstrucción bronquial, posiblemente por secreciones. Atelectasia parcial del lóbulo inferior izquierdo. Dilatación del tronco arterial pulmonar. Adenopatías mediastínicas. Leve enfisema pulmonar. Ateromatosis aorto - coronaria.